Hallazgos:
Tráquea y grandes bronquios permeables, de calibre normal. Opacidades centrolobulillares en vidrio esmerilado de predominio lóbulos superiores, de similares características que en estudio previo, asociada a trazas de enfisema. No observo nódulos pulmonares sólidos. Corazón y vasos del mediastino de calibre y trayecto normales. No hay adenopatías hiliares ni mediastínicas. No hay alteración de la pleura, ni el pericardio. Catéter venoso por yugular derecha con extremo en la unión cavo atrial.

Impresión:
Sin evidencia de diseminación torácica. Signos de bronquiolitis respiratoria y mínimo enfisema, entidades vinculadas al hábito tabáquico.